Hallazgos:
Examen limitado por artefacto de movimiento. Árbol traqueo-bronquial principal permeable. Pulmones adecuadamente insuflados, sin imágenes de condensación. Opacidad nodular con atenuación en vidrio esmerilado de bordes mal definidos de 5 mm en el segmento apical posterior del LSI, de carácter inespecífico (Imagen 40). Superficies pleurales y pericardio sin alteraciones. Corazón de tamaño normal. Grandes vasos mediastínicos de trayecto y calibre normales. Pequeña burbuja aérea en tronco de arteria pulmonar, sin relevancia patológica. No se observan linfonodos mediastínicos aumentados de tamaño. Esqueleto torácico sin lesiones.

Impresión diagnóstica:
Pequeña opacidad nodular con atenuación en vidrio esmerilado en el LSI, inespecífica. No se observan otros hallazgos.